Informe de TC de tórax
Descripción de hallazgos: Árbol traqueo-bronquial principal permeable. Atelectasias bibasales subsegmentarias de predominio izquierdo. No se identifican imágenes de condensación ni nódulos sospechosos. No se observa derrame pleural. Corazón de tamaño normal. Pericardio sin alteraciones. Grandes vasos mediastínicos de trayecto y calibre normales. No se observan linfonodos mediastínicos aumentados de tamaño. Fracturas de la 6ta a la 9na costillas en su aspecto posterolateral, las 7ma y 8va levemente desplazadas.
Impresión: Fracturas costales izquierdas según lo descrito.